TC de tórax
Hallazgos: Persiste un pequeño derrame pleural basal derecho el que ha disminuido notoriamente con respecto a control previo. Persiste la imagen de condensación pulmonar adyacente a la aorta descendente dilatada y con prótesis posiblemente por fenómenos de atelectasia compresiva. No se observa focos de condensación. Silueta cardiaca de tamaño normal.